Informe de TC de tórax
Descripción de hallazgos: Arteria pulmonar adecuadamente opacificada, de calibre normal, sin evidencias de defectos de llene endoluminales. Relación ventrículo derecho/ventrículo izquierdo menor a uno. Traquea y bronquios principales permeables. Campos pulmonares bien expandidos. No hay evidencias de condensaciones ni masas pulmonares. No se observa derrame pleural ni signos de neumotórax. Corazón de tamaño aumentado de tamaño con calcificaciones de arterias coronarias, clips quirúrgicos mediastínicos de cirugías de revascularizacion. No se observan linfonodos mediastínicos aumentados de tamaño. Aorta alongada con calcificaciones en su cayado y segmento descendente. Alambres de estereotomía continuos. Colelitiasis.
Impresión: Examen negativo para TEP. Ateromatosis aortica y coronaria. Cardiomegalia. Colelitiasis.